TC de tórax

Antecedentes:
Neoplasia periampular con metástasis hepáticas. Absceso hepático. Se cuenta con tomografía de noviembre de 2015 para comparar.

Hallazgos:
Tráquea y en la que nos permeables. Leves cambios fibrosos apicales sin variaciones. No se observan focos de condensación. Los pequeños nódulos pulmonares derechos persiste sin variaciones significativas. Una pequeña opacidad basal izquierda, actualmente corresponde a un nódulo de 7 mm (imagen 396) de contornos parcialmente bien definidos y homogéneo. Aorta torácica y arteria pulmonar de calibre conservado. Corazón de tamaño normal. Leve cantidad líquido pericárdico, mayor que en estudio anterior. No se observan adenopatías hiliares o mediastínicas. Linfonodos cervicales inferiores y axilares normales. Vía venosa insinuada en vena cava superior. Estructura ósea sin lesiones destructivas o infiltrativas.

Impresión diagnóstica:
Aparición de un nódulo pulmonar basal izquierdo. Pequeños nódulos pulmonares visualizados previamente sin variaciones. Leve derrame pericárdico.